Tomografía computada de tórax
Hallazgos: Tubo endotraqueal bien situado. Persiste atelectasia y condensación en el LII. Actualmente los bronquios para este lóbulo se observan permeables. Ha aumentado el compromiso pulmonar derecho con focos de condensación en los segmentos basales posterior y lateral y especialmente el segmento superior. Además se observan focos en vidrio esmerilado de distribución peribronquial y opacidades centrolobulillares con morfología de árbol en brote en los lóbulos superiores. Bronquiectasias en el lóbulo superior derecho con impactación mucosa de algunas de ellas. Bronquiectasias cilíndricas en el segmento superior del lóbulo inferior derecho y segmentos basales posteriores bilateralmente, también con impactación mucosa de algunos de ellos. Derrame pleural izquierdo de leve cuantía. Persiste leve neumomediastino residual de ubicación central. Linfonodos mediastínicos levemente aumentados de tamaño. Vía venosa central subclavia derecha con su extremo distal insinuado en vena cava superior. Cámaras cardíacas de tamaño normal. Calcificaciones en paredes aórticas y en arterias coronarias. Sonda enteral avanzada distal al estómago.
Impresión: Neumonía multifocal. Neumomediastino residual. Leve derrame pleural izquierdo